Hallazgos: Árbol traqueo-bronquial principal permeable. Pulmones adecuadamente insuflados. Extensas opacidades en vidrio esmerilado con engrosamiento septal en patrón en empedrado, con pequeños focos de condensación, de distribución peribroncovascular y periférica, de predominio en segmentos posteriores. Bandas parenquimatosas bibasales. Superficies pleurales y pericardio sin alteraciones. Corazón de tamaño normal. Clips de revascularización cardiaca. Calcificación de arterias coronarias. Grandes vasos mediastínicos de trayecto y calibre normales. Calcificaciones parietales aórticas y supraaórticas. Adenopatías subcarinales de hasta 12 mm. Osteopenia difusa con focos escleróticos, sugerente de osteodistrofia renal. Alambres de esternotomía alineados. Aumento del tamaño tiroideo. Hernia hiatal por deslizamiento con ascenso del fondo gástrico, sin complicaciones.
Impresión: Hallazgos tomográficos altamente sugerentes de neumonía por COVID-19. Ateromatosis aortocoronaria y de vasos supraaórticos. Bocio tiroideo. Hernia hiatal.